TC de tórax

Hallazgos:
Árbol traqueo-bronquial principal permeable. Bronquieectasias cilíndricas en lóbulo medio, segmento anterior del lóbulo superior derecho y lóbulo inferior izquierdo. No se observa imágenes de condensación. Lesión nodular solida de 16 mm, con broncograma aéreo y tracción de la pleura adyacente, ubicado en el segmento apicoposterior del lóbulo superior izquierdo (imagen 46). Tenues opacidades irregulares en segmentos basales bilaterales. Cisura accesoria del lóbulo superior izquierdo, como variante anatómica. No se observa derrame pleural ni pericárdico. Corazón de tamaño normal. Ateromatosis coronaria. El tronco de arteria pulmonar mide 29 mm. Ateromatosis aortica y de vasos supraaórticos. Linfonodos cervicales inferiores, hiliares, mediastínicos y axilares bilaterales de hasta 18 mm. Esqueleto torácico sin lesiones traumáticas ni infiltrativas evidentes. Glándula tiroides heterogénea, con pequeños nódulos hipodensos.

Impresión:
Adenopatías multicompartimentales, considerar síndrome linfoproliferativo dentro de los diagnósticos diferenciales. Nódulo del lóbulo superior izquierdo sospechoso de lesión neoplásica. Bronquiectasias y mínimas zonas de fibrosis pulmonar. Ateromatosis aorto-coronaria.